TC de tórax
Hallazgos: Pulmones adecuadamente insuflados. Foco de condensación en el núcleo de los segmentos basal posterior y lateral del lobulo inferior derecho, con opacidad en vidrio esmerilado hacia la periferia de dichos segmentos. No se observa adenopatías mediastínicas. No se observa derrame pleural ni neumotórax. Camaras cardíacas de tamaño normal. Dispositivo de marcapasos en región pectoral izquierda. Electrodo situado en ventrículo derecho. Restos de electrodo abandanado a nivel de la desembocadura del seno coronario a aurícula derecha.